Tomografía computada de tórax
Hallazgos: Tráquea y vía aérea principal permeable, de calibre normal. Pequeño traqueocele de 3 mm. postero-lateral derecho. Pequeñas atelectasias subsegmentarias en ambas bases pulmonares, asociada a leve derrame pleural bilateral, algo mayor a izquierda. También se observan algunas opacidades parchadas en vidrio esmerilado en ambos campos pulmonares, inespecíficas y tenues opacidades nodulares centrolobulillares que sugieren un cuadro inflamatorio/infeccioso de la vía aérea pequeña. En ambos pulmones se identifica algunos nódulos mejor definidos, no mayores de 5 mm . Corazón de tamaño normal. Grandes vasos mediastínicos sin alteraciones. No se observan adenopatías mediastínicas. Adenopatía hiliar derecha de 17 mm.
Impresión diagnóstica: Adenopatia hiliar derecha. Focos de atenuación en vidrio esmerilado y densidades centrolobulillares compatibles con compromiso inflamatorio de la vía aérea pequeña. Pequeños nódulos pulmonares sólidos bilaterales de naturaleza indeterminada.